TC de tórax

Descripción de hallazgos:
Adecuada opacificación del tronco de la arteria pulmonar, de calibre normal (23 mm de diámetro). No se observan defectos de llenado sugerentes de trombo hasta ramas segmentarias. Corazón de tamaño conservado. Relación VD/VI menor a 1. Grandes vasos mediastínicos de calibre y trayecto conservado. Se observan múltiples placas de ateroma calcificadas a nivel de arteria braquiocefálica, subclavia izquierda y aorta, al igual que en arterias coronarias. No se evidencian linfonodos aumentados de tamaño a nivel mediastínico o hiliar. Árbol traqueobronquial principal permeable. Pequeñas atelectasias subsegmentarias periféricas en segmentos basales, lóbulo medio y língula. Leve engrosamiento bronquial central, asociado a algunas imágenes diverticulares en bronquios principales y segmentarios. Engrosamiento peribroncovascular axial y periférico asociado a septos engrosados y edema del celular subcutáneo. Persisten las múltiples imágenes nodulares en ambos campos pulmonares, la mayor de 3,5 mm en el segmento superior del lóbulo inferior izquierdo. Nódulo calcificado de 5 mm en el segmento lateral del lóbulo medio. Derrame pleural laminar bilateral. No se observa neumotórax.

Impresión diagnóstica:
Examen sin evidencia de TEP. Signos de edema pulmonar. Múltiples pequeños nódulos pulmonares de naturaleza indeterminada, sin variaciones. Ateromatosis cálcica aórtica y coronaria.